Hallazgos: Adecuada opacificación de la arteria pulmonar y de sus ramas principales. Disminución progresiva de la representación del árbol arterial pulmonar hacia las ramas subsegmentarias y distales, posiblemente por fenómenos de bajo flujo, sin identificar defectos de llene abruptos sugerentes de tromboembolismo. Tronco de la arteria pulmonar aumentado de calibre, mide hasta 39 mm. Corazón aumentado de tamaño en forma global, con relación VD / VI menor de 1. Tenues calcificaciones en vasos coronarios. Grandes vasos mediastínicos de calibre y trayecto conservado. Placas parietales calcificadas en el arco aórtico. Pericardio fino, sin derrame significativo. Tubo traqueal a 25 mm de la carina, en situación baja. Tráquea distal y bronquios principales permeables. Artefacto de movimiento que limita la evaluación parenquimatosa, en este contexto no se identifican focos de condensación ni nódulos pulmonares sospechosos. Engrosamiento septal liso bilateral, de aspecto congestivo. Leve derrame pleural bilateral con atelectasia parcial de ambos lóbulos inferiores y subsegmentarias del aspecto posterior de ambos lóbulos superiores, mayor a izquierda. Linfonodos mediastínicos menores de 10 mm. Esqueleto torácico sin lesiones agresivas evidentes. Vía venosa yugular derecha con extremo distal en unión cavo atrial.
Impresión: Examen sin evidencia tromboembolismo pulmonar. Signos de congestión pulmonar. Cardiomegalia. Dilatación del tronco de la arteria pulmonar. Leve derrame pleural bilateral asociado atelectasia parcial de ambos lóbulos inferiores. Ateromatosis aortocoronaria.